TC DE TÓRAX
DESCRIPCIÓN DE HALLAZGOS: Árbol traqueo-bronquial principal permeable. Nódulo de 5 mm en lóbulo superior izquierdo (imagen 119). Nódulo de 7 mm en lóbulo inferior izquierdo (imagen 254). Nódulo de 4 mm en lóbulo inferior derecho (imagen 209). Superficies pleurales y pericardio sin alteraciones. Corazón de tamaño normal. Grandes vasos mediastínicos de trayecto y calibre normales. Múltiples adenopatías en el mediastino, que alcanzan los 20 mm en su eje menor, en compartimentos paratraqueales , hiliares bilaterales, paraaórticas, subcarinales y subaórticas. Adenopatías cervicales inferiores, supra e infraclaviculares. Adenopatías superficiales y profundas en la axila derecha, de la de mayor tamaño corresponde a una adenopatía superficial que mide 44 mm y determina tumefacción. Esqueleto torácico sin lesiones traumáticas o destructivas, con leves cambios degenerativos multisegmentarios.
IMPRESIÓN: Múltiples adenopatías mediastínicas, axilares y cervicales consistente con cuadro linfoproliferativo. Nódulos pulmonares de naturaleza indeterminada.